TOMOGRAFÍA COMPUTADA DE TÓRAX

HALLAZGOS:
Tráquea y bronquios fuentes permeables, de calibre conservado. Volúmenes pulmonares disminuidos especialmente de los lóbulos inferiores. Opacidades reticulares subpleurales, bilaterales y simétricas asociadas a bronquiectasias por tracción, en segmentos anterolaterales de los lóbulos superiores y en porciones posteriores y basales de lóbulos inferiores. Pequeños quistes subpleurales, sin identificar panal de abeja. No se observa nódulos de carácter sospechoso. No se observa linfonodos mediastínicos mayores de 10 mm. Corazón de tamaño normal. Aorta de calibre conservado y trayecto tortuoso. Ateromatosis calcificada en aorta y vasos supraaórticos. Tronco de la arteria pulmonar de calibre normal, mide 29 mm. No se observa derrame pericárdico ni pleural. Esqueleto torácico sin lesiones destructivas. Cambios degenerativos en columna dorsal. Hernia hiatal por deslizamiento. En el hígado se identifica tres lesiones de aspecto quístico, la de mayor tamaño en lóbulo derecho, que mide 12 mm.

IMPRESIÓN:
Enfermedad pulmonar difusa con fibrosis, con patrón de probable UIP. Esto puede corresponder a una UIP o a una NSIP fibrosa. Ateromatosis aórtica y de vasos supraaórticos. Hernia hiatal.